TC de tórax
Descripción de hallazgos: Árbol traqueobronquial principal permeable con algunas secreciones en tráquea y bronquios principales. Pequeños traqueoceles en el aspecto posterolateral derecho, sin signos de complicación Algunas bronquiectasias cilíndricas bilaterales de predominio en lóbulos inferiores. Extenso compromiso pulmonar bilateral caracterizado por enfisema centrolobulillar destructivo y paraseptal, que comprometen prácticamente todos los lóbulos pulmonares, de predominio hacia las regiones superiores de ambos campos pulmonares, existiendo discreto respeto subpleural hacia las bases. Al comparar con estudio del 2011 ha progresado levemente. Han aparecido dos nódulos pulmonares sólidos de 7 mm, uno en el segmento basal lateral del lóbulo inferior derecho (imagen 199) y otro en el segmento basal posterior del lóbulo inferior derecho (imagen 243). No se observan focos de condensación. No se observa derrame pleural. Mínima cantidad de líquido pericárdico. Aorta torácica de calibre normal. El tronco de la arteria pulmonar dilatado, mide 37 mm. Algunas calcificaciones parietales en arterias pulmonares de ambos lóbulos inferiores. Calcificaciones parietales en aorta torácica, vasos supraaórticos y extensas en vasos coronarios. Pequeña arteria bronquial derecha que nace desde la arteria subclavia derecha, menor de 2 mm. Corazón aumentado de tamaño a expensas de cavidades derechas. No observo linfonodos mediastínicos aumentados de tamaño. No identifico lesiones óseas de aspecto agresivo en el esqueleto torácico. Hemangioma en cuerpo vertebral dorsal bajo.
Impresión: Nódulos pulmonares sólidos derechos, de naturaleza indeterminada. Enfisema pulmonar destructivo. Dilatación del tronco de la arteria pulmonar, que puede traducir hipertensión pulmonar. Cardiomegalia, con dilatación de cavidades derechas. Ateromatosis aórtica, coronaria y de vasos supraaórticos.